TOMOGRAFÍA COMPUTADA DE TÓRAX

HALLAZGOS:
Árbol tráqueo-bronquial principal permeable. Secreciones traqueales superiores. Grandes vasos mediastínicos de trayecto y calibre normal. Foco de condensación en ambos lóbulos inferiores asociado a derrame pleural bilateral, mayor a izquierda. Adenopatía mediastínica paratraqueal superior izquierda de 13 mm de diametro. En los restantes grupos mediastínicos los linfonodos no sobrepasan los 10 mm en el eje menor. Nódulos pulmonares bilaterales (4), todos menores a 4 mm. Corazón de tamaño normal. Calcificaciones parietales aórticas Lesiones óseas mixtas predominantemente blásticas en todo el esqueleto visible. Dos nodulos subcutaneos de aproximadamente 15 mm de diametro en la región pectoral izquierda.

IMPRESIÓN:
Condensacion pulmonar bibasal, No es posible precisar si corresponden a focos neumónicos o atelectasia pasiva . Derrame pleural bilateral Signos de metástasis óseas. Pequeños nódulos pulmonares de naturaleza indeterminada. Nodulos subcutaneos en pared toracica